Informe de TC de tórax

Hallazgos:
Traquea y bronquios permeables y de calibre normal. Pequeño nódulo de 4 mm. en el segmento posterior del lóbulo inferior izquierdo. Superficies pleurales normales. La aorta ascendente mide 35 mm. y la descendente 21 mm. El tronco de la arteria pulmonar principal mide 20 mm. Corazón de tamaño normal. Linfonodos mediastínicos sin alteración.

Impresión:
Pequeño nódulo pulmonar izquierdo de naturaleza indeterminada.